Informe de TC de tórax

Antecedentes: Ca de colon sigmoides. Se cuenta con tomografía de marzo para comparar. Ilíacos. La 1º que permeable, de calibre normal. No se observan focos de condensación ni nódulos sospechosos. Superficies pleurales normales, sin derrame. Corazón y grandes vasos del mediastino sin cambios. Ha disminuido de tamaño una adenopatía paratraqueal superior izquierda que medía 9 mm, mide 6 mm. También ha disminuido de tamaño la adenopatía paracardíaca que medía 9 mm, actualmente mide también 6 mm. No se observan lesiones óseas. Engrosamiento de la piel en la región axilar y leve cambios inflamatorios a este nivel en el tejido subcutáneo asociado adenopatías, sin cambios.

Impresión:
Inicio de tamaño de adenopatías paratraqueal superior y que no hay para cardíaca. Leves cambios inflamatorios axilares y adenopatías a este nivel sin cambios.